Antecedentes clínicos:
Sepsis foco por precisar. Su cuenta con tomografía computada del 09/03 para comparar.

Hallazgos:
Ha desaparecido el extenso derrame pleural bilateral y los focos de condensación de los lóbulos superiores, persistiendo densidades lineales de aspecto residual. Tubo de traqueotomía en posición adecuada. Distal a el tubo, la tráquea y bronquios principales se observa permeables. Línea venosa con su extremo distal en vena cava superior. A nivel de la vena cava superior se observa defecto de llene sugerente de trombo adosado al extremo distal del catéter. Diminución de tamaño de las adenopatías mediastínicas.